Tomografía computada de tórax

Descripción de hallazgos:
Examen limitado por artefacto de movimiento respiratorio. Traquea y bronquios principales permeables, con algunas imágenes de impactación mucosa endoluminales. Traqueostomía aparentemente bien situada. Foco de condensación en el segmento posterior del lóbulo superior derecho y opacidades de relleno alveolar bilaterales en lóbulo medio y lóbulos inferiores. Gran colección líquida -aérea en el espacio pleural izquierdo y otra similar más pequeña en plano cisural a derecha. Tubo pleural izquierdo con extremo en el vértice del hemitórax izquierdo. Aorta permeable, con leve dilatación de la región sinusal. Defecto lineal en la vena yugular derecha, sugerente de trombo. Arteria pulmonar de calibre normal. Corazón de tamaño conservado. Moderado derrame pericárdico. Linfonodos mediastínicos aumentados de tamaño hasta 12 mm a nivel subcarinal.

Impresión:
Hidroneumotórax tabicado bilateral mayor a izquierda. Foco de condensación y opacidades de relleno alveolar pulmonares bilaterales. Moderado derrame pericárdico. Signos de trombosis parcial de vena yugular interna derecha. Adenopatías mediastínicas.